TC de tórax

Antecedentes. Aspergilosis pulmonar en tratamiento, leucemia células velludas. Se compara con examen de 22 de agosto de 2017. Hemos. Vía aérea principal permeable. Persiste sin cambios el foco de relleno alveolar del segmento apicoposterior del lóbulo superior izquierdo. Los nódulos pulmonares descritos previamente no han variado en número ni tamaño, el mayor de 7 mm en el segmento anterior del lóbulo superior derecho. Bandas parenquimatosas en língula y lóbulos inferiores, sin cambios. Atelectasia parcial del lóbulo medio. Derrame pleural laminar bilateral mayor a derecha, de discreta menor cuantía. Grandes vasos mediastínicos de calibre conservado. Calcificaciones parietales aórticas y en troncos supraaórticos. Corazón de tamaño normal. Leve derrame pericárdico, también sin cambios. Calcificaciones coronarias. No se observa adenopatías mediastínicas. Esqueleto torácico sin lesiones infiltrativas.

Impresión:
Derrame pleural laminar bilateral. Resto del examen sin cambios significativos.